Hallazgos:
Árbol traqueobronquial principal permeable. Grandes vasos mediastínicos de trayecto y calibre normal. Ateromatosis cálcica del arco aórtico. La masa del lóbulo superior derecho no presenta cambios significativos con respecto al examen previo. Persisten los nódulos calificados decritos en examen eanterior, sin cambios. Enfisema centrolobulillar con predominio en lóbulos superiores, sin cambios. No se observa derrame pleural. No se observa linfonodos mediastínicos aumentados de tamaño. Corazón de tamaño normal. Barras de fijación en columna lumbar.

Impresión:
Control de ca pulmonar, sin cambios respecto a examen previo.